Hallazgos: Examen técnicamente adecuado, con buena opacificación de la arteria pulmonar y sus ramas. No se observan defectos de llene en el árbol arterial pulmonar compatibles con trombos. Tronco de la arteria pulmonar de 24 mm de diámetro. Cámaras cardiacas de tamaño conservado, con relación VD/VI < 1. Escasas calcificaciones en vasos coronarios izquierdos. Grandes vasos mediastínicos de trayecto y calibre conservados. Placas ateromatosas hipodensas en arco y porción descendente de la aorta, con algunas calcificaciones. Adenopatía paratraqueal inferior derecha de 20 mm. Leve cantidad líquido pericárdico. No se observa derrame pleural. Árbol traquebronquial principal permeable. Parénquima pulmonar sin imágenes de condensación. Finas atelectasias basales izquierdas. Pequeño nódulo sólido de 5 mm en el segmento anterior del LSD (Imagen 106). No se identifican otros nódulos mayores de 5 mm. Nódulo calcificado benigno en el segmento basal posterior del LII (Imagen 225). Esqueleto torácico sin lesiones destructivas evidentes. Imagen en cuerpo vertebral de T10, con el aspecto de un hemangioma. Calcificación en el plano glandular mamario derecho. Pequeña calcificación en lóbulo tiroideo izquierdo.
Impresión: Examen sin evidencias de tromboembolismo pulmonar. Pequeño nódulo sólido en lóbulo superior derecho, de naturaleza indeterminada. Adenopatía paratraqueal derecha de naturaleza indeterminada. Ateromatosis aórtica.